INFORME DE TC DE TÓRAX

HALLAZGOS:
Arbol traqueobronquial principal permeable. Mínimo enfisema pulmonar paraseptal en lóbulos superiores. No observo áreas de condensación ni signos de compromiso pulmonar intersticial. Hay un nódulo subpleural parcialmente calcificado, de 5 mm en el segmento basal medial del lóbulo inferior derecho. En el mediastino no se demuestra adenopatías, hay algunas calcificaciones en el arco aórtico. Aorta y arteria pulmonar de calibre normal. Corazón de tamaño normal. No hay alteraciones pericárdicas ni derrame pleural.

IMPRESIÓN:
Mínimo enfisema pulmonar, pequeño granuloma parcialmente calcificado derecho.